TC de tórax

Hallazgos:
Árbol traqueo-bronquial principal permeable. Pulmones sin imágenes de condensación. Enfisema pulmonar es de predominio centrolobulillar mayor en los lóbulos superiores. Nódulo de 3 mm en el lóbulo inferior izquierdo de (imagen 88. Opacidad nodular de 4 mm en el lóbulo medio, de aspecto benigno. Superficies pleurales y pericardio sin alteraciones. Corazón con prominencia del VI. Algunas placas calcificadas coronarias. Grandes vasos mediastínicos de trayecto y calibre normales. Ateromatosis aortica calcificada de moderada cuantía. No se observan linfonodos mediastínicos mayores de 10 mm. Linfonodo retrocrural de 6 mm. a derecha. Esqueleto torácico sin lesiones traumáticas ni infiltrativas evidentes. Quiste renal derecho y contorno nodular renal inferior derecho.

Impresión:
Enfisema pulmonar. Pequeño nódulo pulmonar izquierdo, inespecífico. Ateromatosis aortica y coronaria. Quiste renal y contorno nodular renal derecho. Se sugiere considerar evaluación con ecotomografía.